Antecedentes: Sepsis de foco pleuropulmonar.
Descripción de hallazgos: Tráquea y bronquios permeables. Foco de condensación en el segmento lingular y apicoposterior del lóbulo superior izquierdo, rodeado de halo de vidrio esmerilado. Con este examen sin uso de contraste no se observan evidentes focos de necrosis pulmonar. Pequeños focos de vidrio esmerilado y condensación peribronquiales en el lóbulo superior derecho. Leve atelectasia posterior bilateral. Banda atelectásica basal izquierda y segmento basal anterior derecho. Derrame pleural marginal izquierdo. Aorta torácica y arteria pulmonar de calibre conservado. Placas de calcio la pared aórtica y en arterias coronarias. Corazón de tamaño normal. No se observan adenopatías mediastínicas o hiliares. Linfonodos cervicales inferiores y axilares normales. Estructura ósea sin lesiones destructivas o infiltrativas.
Impresión diagnóstica: Focos de relleno alveolar mayor en el lóbulo superior izquierdo compatible con neumonía. Derrame pleural marginal izquierdo.